TOMOGRAFÍA COMPUTADA DE TÓRAX

HALLAZGOS:
Calcificaciones parietales a nivel del arco aórtico. A nivel del arco aórtico, distal al nacimiento de la arteria subclavia izquierda, se observa un área de mayor densidad en forma de semiluna en la fase sin contraste, que no se contrasta tras la administración de contraste, y que se extiende por la aorta descendente hasta el origen de las arterias renales, compatible con un hematoma intramural. En el espesor de este hematoma se observa dos salientes de perfil a nivel del inicio de la aorta descendente que podrían corresponder a ulceras penetrantes. Aorta ascendente mide 4 cm de diámetro. Ramas de la aorta abdominal permeables. Traquea y árbol bronquial principal permeable. Parénquima pulmonar sin alteraciones. No se observa derrame pleural. Incidentalmente se observa a nivel de la pelvis renal derecho un calculo coraliforme con extensión hacia todos los grupos caliciarios asociado a leve hidroureteronefrosis ipsilateral. Vesícula biliar distendida de pared fina y contenido hiperdenso en su interior que podría corresponder a litiasis.

IMPRESIÓN:
Hallazgos compatibles con hematoma de aorta descendente intramural tipo B de Stanford ( asociado a dos imágenes sugerentes de ulceras penetrantes). Calculo coralifornme renal derecho asociado a leve hidroureteronefrosis. Imagenes sugerentes de colelitiais evaluar con ultrasonido.